Tomografía computada de tórax
Descripción de hallazgos: Adecuado contraste de la arteria pulmonar y sus ramas, sin identificarse defectos de llene sugerentes de trombos. Tronco de la arteria pulmonar de calibre conservado. Corazón aumentado de tamaño en forma global, con adecuada relación entre sus cámaras. Aumento de grosor de las paredes de VI. No se observa derrame pericárdico. Aorta torácica de calibre normal, con placas de ateroma hipodensas parietales. Linfonodos subcarinales e hiliares derechos aumentados de tamaño hasta 16 mm. Catéter yugular derecho con extremo distal en vena cava superior. Sonda enteral avanzada a abdomen. Leve derrame pleural bilateral. Vía aérea principal permeable. Tubo traqueal bien posicionado. Atelectasia parcial del lóbulo inferior izquierdo. Persiste extenso foco condensación que compromete gran parte del lóbulo inferior derecho, heterogéneo en su densidad, han aumentado de extensión las áreas hipodensas y las imágenes cavitadas, especialmente en los segmentos basales. Moderado enfisema pulmonar centrolobulillar y paraseptal. Focos de condensación nodulares en el segmento apical del lóbulo superior derecho, uno de ellos cavitado, de aproximadamente 25 mm. También han aparecido nódulo en la periferia del lóbulo medio, el mayor cavitado de 15 mm en el segmento medial. Secuela de fractura del octavo arco costal anterior derecho. No se observa lesiones óseas infiltrativas.
Impresión diagnóstica: Sin evidencias de tromboembolismo pulmonar. Extensa neumonía del lóbulo inferior derecho, con aumento de su componente necrotizante. Focos nodulares de relleno alveolar en el lóbulo superior derecho, uno de ellos cavitado y nódulos cavitados en el lóbulo medio, sugerentes de embolías sépticas. Leve derrame pleural bilateral. Cardiomegalia e hipertrofia ventricular izquierda. Adenopatías hiliares derechas y subcarinales. Ateromatosis aórtica.